HALLAZGOS:
Se logra adecuado contraste a nivel de arteria pulmonar y ramas segmentarias. Se observa un defecto de llene central en una rama subsegmentaria para el segmento basal posterior derecho, compatible con un trombo. El restante árbol arterial bronquial no muestra defectos de llene. Arteria pulmonar a nivel de la bifurcación de calibre normal, mide 28mm. Aorta de calibre normal, con calcificaciones en el arco, aorta descendente y en vasos supra-aórticos. Cámaras cardiacas de tamaño normal, sin desviación septal y con relación VD/VI menor a 1. Calcificaciones en arterias coronarias. Pericardio sin alteraciones. Tráquea y bronquios principales permeables, con engrosamiento bronquial en lóbulos inferiores e impactación mucosa en algunos bronquios subsegmentarios de ambos lóbulos inferiores. Focos de opacidad en vidrio esmerilado parchados en ambos lóbulos superiores y língula Opacidades parenquimatosas y algunas nodulares, en el lóbulo inferior izquierdo. Nódulo de 5mm en el segmento basal posterior del LII, indeterminado. Moderado enfisema paraseptal y centrolobulillar de predominio en lóbulos superiores. Bula apical derecha de hasta 61 mm de diámetro mayor. No hay derrame pleural No se observa linfonodos mediastínicos aumentados de tamaño. Algunos linfonodos calcificados en mediastino. Esqueleto óseo torácico sin lesiones agresivas. Pequeña hernia hiatal.

IMPRESIÓN DIAGNÓSTICA:
Tromboembolismo pulmonar en rama subsegmentaria para el segmento basal posterior derecho, sin signos de sobrecarga ventricular, de aspecto agudo. Focos de vidrio esmerilado y opacidades parenquimatosas, de posible origen inflamatorio- infeccioso. Ateromatosis aorto-coronaria y de vasos supraaórticos. Moderado enfisema pulmonar. Bula apical derecha. Hernia hiatal.